Tomografía computada de tórax
Hallazgos: Vía aérea principal permeable. No se observa focos de condensación ni nódulos pulmonares sospechosos. No se observa derrame pleural. Falta de representación de la vena yugular interna izquierda. Los restantes vasos mediastínicos son de calibre normal, permeables. Corazón de tamaño normal. No se observa adenopatías mediastínicas ni axilares. Esqueleto torácico sin lesiones infiltrativas ni traumáticas.
Impresión: Signos de trombosis crónica de vena yugular interna izquierda. Resto del examen sin hallazgos significativos.